Informe de TC de tórax
Hallazgos: Tráquea y bronquios principales permeables y de calibre conservado. En el lóbulo inferior izquierdo se observa una masa de aspecto neoplásico, de contornos espiculados, de 3.9 x 2.6 cm de diámetro, con marcada vascularización visible luego del uso de contraste endovenoso. Esta lesión se relaciona con los bronquios de la pirámide basal, especialmente los del segmento antero medial y lateral. El bronquio de este primer segmento se encuentra ocluido y el del segmento lateral disminuido levemente de calibre. Se observa una banda atelectásica que contacta esta lesión con la superficie pleural. Engrosamiento del ligamento pulmonar inferior. Al comparar con examen previo Esta masa ha disminuido de volumen y el diámetro máximo previamente era de 6 cm. En el segmento antero medial del lóbulo inferior izquierdo se observa un nódulo adyacente a la masa descrita de 7 mm. En el resto del parénquima no se observan nódulos. En el mediastino los grandes vasos presentan configuración y calibre normal. Ateromatosis aórtica y de arterias coronarias. Corazón de tamaño normal. La adenopatía subcarinal ha disminuido significativamente de tamaño actualmente este ganglio mide 2.3 cm de diámetro mayor. Glándulas suprarrenales normales. No se identifica lesiones óseas.
Impresión diagnóstica: Masa pulmonar en el lóbulo inferior izquierdo de aspecto neoplásico, que ha disminuido de tamaño, al comparar con estudio previo. Disminución de tamaño de la adenopatía mediastínica subcarinal. Ateromatosis aórtica y de arterias coronarias.